Informe de TC de tórax

Hallazgos:
Examen técnicamente adecuado, con buena opacificación de la arteria pulmonar y sus ramas. No se observan defectos de llene en el árbol arterial pulmonar compatibles con trombos. Tronco de la arteria pulmonar de 25 mm de diámetro. Cámaras cardiacas de tamaño conservado, con relación VD/VI < 1. Grandes vasos mediastínicos sin alteraciones. Ateromatosis cálcica de la aorta y vasos supraaórticos. No se observan linfonodos mediastínicos aumentados de tamaño. Adenopatía retrocural de 16 mm. Masa pulmonar izquierda conocida de 58 x 46 mm, en el eje axial. Derrame pleural bilateral, de mayor cuantía a izquierda. El derecho se asocia a numerosos nódulos más evidentes en la cisura mayor y menor. En el lado izquierdo ha aparecido derrame pleural moderado con nódulos también en su espesor. Discretas áreas de enfisema centrolobulillar. Atelectasias discoideas bibasales. Nódulo tiroideo derecho parcialmente calcificado de 12 mm. Espondilosis, discopatía degenerativa y artrosis facetaria multisegmentaria. No se observan lesiones óseas destructivas. Nódulos suprarrenales de 31 mm a derecha y de 46 mm izquierda. Lesión quística del cuello pancreático de 9 mm, inespecífica.

Impresión:
Examen sin evidencias de tromboembolismo pulmonar. Masa neoplásica pulmonar izquierda. Metástasis pleurales bilaterales con derrame moderado en el lado izquierdo y leve a derecha. Enfisema pulmonar. Metástasis suprarrenales. Adenopatía retrocrural probablemente implante secundario.